Antecedentes clínicos: Fibrosis pulmonar. Tos y sensación febril. Obs neumonía complicada.
Descripción de hallazgos: Tráquea y bronquios permeables. Secreciones en el bronquio fuente derecho. Signos enfermedad pulmonar intersticial caracterizado por opacidades lineales e interfases irregulares de predominio periférico asociado a bronquiectasias por tracción. No se observan focos de condensación ni nódulos sospechosos. Superficies pleurales normales, sin derrame. Aorta torácica y arteria pulmonar de calibre conservado. Corazón de tamaño normal. No se observan adenopatías hiliares o mediastínicas. Estructura ósea sin lesiones. Litiasis renal derecha como hallazgo incidental.
Impresión diagnóstica: Examen sin hallazgos sugerentes de neumonía. Enfermedad pulmonar intersticial con patrón de posible UIP.